TOMOGRAFÍA COMPUTADA DE TÓRAX
DESCRIPCIÓN DE HALLAZGOS: Tráquea y bronquios permeables. En el segmento lingular inferior se observa un foco de condensación pulmonar y broncograma aéreo en su interior con leve dilatación bronquial. Pequeñas imágenes quísticas bilaterales de hasta 9 mm. de diámetro, escasas. Superficies pleurales normales. Grandes vasos de calibre y configuración normal. La arteria pulmonar principal mide 20 mm. Corazón de tamaño normal. Linfonodos mediastínicos sin alteración.
IMPRESIÓN: Leve enfisema pulmonar. Foco de condensación con broncograma aéreo y leve dilatación bronquial en el segmento lingular inferior.